Informe de TC de tórax

Hallazgos:
Sospecha de enfermedad pulmonar difusa, condensación del lóbulo inferior izquierdo. Hallazgos. Vía aérea principal permeable. Leve ascenso de la cúpula frénica izquierda. No se observa focos de condensación. Retículo periférico bilateral de predominio basal, asociado a algunas bronquiectasias y bronquiolectasias por tracción y tenue vidrio esmerilado, sin panalización. No se observa nódulos pulmonares de carácter sospechoso. Superficie pleural lisa, sin derrame. Grandes vasos mediastínicos de calibre normal. Calcificaciones parietales aórticas. Corazón de tamaño normal. No se observa derrame pericárdico. Calcificaciones en arterias coronarias. Linfonodos mediastínicos menores de 10 mm. Hernia hiatal por deslizamiento. Sin lesiones óseas de carácter agresivo.

Impresión:
Enfermedad pulmonar difusa con elementos de fibrosis, con patrón de probable UIP. Ateromatosis aortocoronaria. Hernia hiatal.